Informe de TC de tórax
Hallazgos: Adecuado contraste de la arteria pulmonar y sus ramas. No se observa defectos de llene sugerentes de trombos. Tronco arterial pulmonar de calibre normal, mide 26 mm. Corazón aumentado de tamaño, por dilatación de las cámaras izquierdas. Extensas calcificaciones en el anillo mitral. Aumento de grosor de las paredes de VI. Leve cantidad de líquido pericárdico. Calcificaciones en arterias coronarias. Aorta torácica de calibre normal, con calcificaciones parietales. Derrame pleural laminar bilateral. No se observa adenopatías. Vía aérea principal permeable. Engrosamiento difuso de las paredes bronquiales. Vidrio esmerilado parcheado difuso bilateral de predominio perihiliar. No se observa focos de condensación ni nódulos pulmonares de aspecto sospechoso. Discreto engrosamiento septal liso en lóbulos superiores. Esqueleto torácico sin lesiones destructivas. Tiroides aumentada de tamaño, con nódulos bilaterales, el mayor a izquierda.
Impresión: Sin evidencias de tromboembolismo pulmonar. Vidrio esmerilado pulmonar bilateral, que puede ser de origen inflamatorio o congestivo. Dilatación de cámaras cardíacas izquierdas e hipertrofia ventricular izquierda, con signos de valvulopatía mitral. Derrame pleural y pericárdico laminar. Ateromatosis aortocoronaria.